HALLAZGOS:
Examen con buena opacificación de la arteria pulmonar y sus ramas. Artefactos de movimiento lo que limita la evaluación. Defectos de llene centrales compatibles con trombos de aspecto agudo en las ramas de la arteria pulmonar para los segmentos lingular del lóbulo superior izquierdo y basales lateral y posterior del lóbulo inferior izquierdo. Tronco de la arteria pulmonar de 26 mm de diámetro. Cámaras cardiacas de tamaño conservado, con relación VD/VI < 1. Grandes vasos mediastínicos sin alteraciones. Múltiples adenopatías mediastínicas de hasta 19 mm paratraqueales superiores e inferiores y subcarinales. Pericardio sin alteraciones. Amputación del bronquio principal derecho y disminución de calibre de la tráquea en su tercio inferior. Derrame pleural masivo derecho de densidad homogénea (15 UH) con desviación del mediastino a izquierda y colapso completo del pulmón derecho. El pulmón izquierdo presenta múltiples nódulos de aspecto secundario asociado a engrosamiento septal nodular probablemente secundario a diseminación linfática de su primario conocido. Esqueleto torácico si con lesiones posterior, osteolíticas en algunos cuerpos vertebrales dorsales y medios y en la escápula izquierda. Secuelas de fractura en el arco posterior de la novena costilla izquierda. Múltiples lesiones focales hepáticas hipodensas de aspecto secundario. Nódulos tiroideos hipodensos izquierdos. Tubo pleural con extremo distal en el tercio superior del hemitórax derecho.

IMPRESIÓN:
Tromboembolismo pulmonar de ramas segmentarias del lóbulo inferior izquierdo. Derrame pleural masivo derecho con desviación del mediastino a izquierda y colapso completo del pulmón derecho. Múltiples nódulos pulmonares izquierdos de aspecto secundario. Lesiones focales hepáticas de aspecto metastásico. Lesiones osteolíticas en el esqueleto axial.